Informe de TC de tórax

Descripción de hallazgos:
Examen técnicamente adecuado, con buena opacificación de la arteria pulmonar y sus ramas. Tronco de la arteria pulmonar de 35 mm de diámetro,sus ramas derecha e izquierdas permeables. Existe defecto de llene endoluminal sugerente de trombo a nivel de las arteria segmentaria para lóbulo medio asociado a foco de condensación con opacidades en vidrio esmerilado , compatibles con infarto pulmonar en el lóbulo medio. Corazón aumentado de tamaño en forma global.Adelgazamiento anteroseptoapical del ventrículo izquierdo. Relación VD/VI < 1.Placas de ateroma calcificadas en arteria coronaria derecha. Grandes vasos mediastínicos con disposición normal. Linfonodos mediastinicos aumentados de tamaño para traqueal superior e inferior y subcarinales de hasta 12 mm de diámetro menor. Superficies pleurales y pericardio sin alteraciones. Árbol traqueo-bronquial principal permeable. Bandas de atelectasia basales mayor a derecha Quistes pulmonares en segmento apico poterior del LSU mide 2.8 mm y segmento basal medial del LID mide 7mm.

Impresión:
Signos de tromboembolismo pulmonar de ramas segmentarias para el LM asociado a infarto pulmonar Dilatación del tronco de la arteria pulmonar sugerente de hipertensión pulmonar. Cardiomegalia. Imagen sugerente de secuela de infarto anteroseptoapical del ventrículo izquierdo.